TC de tórax

Descripción de hallazgos:
Vía aérea principal permeable. No se identifican focos de condensación. Atelectasias subsegmentarias en el segmento basal posterior del lóbulo inferior derecho. No se identifican nódulos pulmonares mayores de 4 mm. Derrame pleural derecho de leve cuantía. Grandes vasos mediastínicos de trayecto y calibre conservados. Corazón de tamaño normal. Linfonodo para-cardíaco derecho de 7 mm. Esqueleto sin evidencia de compromiso secundario.

Impresión:
Derrame pleural derecho de leve cuantía. Atelectasias subsegmentarias basales derechas. Linfonodo para-cardíaco derecho aumentado de tamaño.